Hallazgos: Árbol tráqueo bronquial principal permeable. Pequeño traqueocele. Aorta y grandes vasos mediastínicos de calibre y trayecto conservado. Las cámaras cardiacas son de amplitud conservada. Calcificaciones de arterias coronarias. Se observan calcificaciones parietales a nivel del arco aórtico y aorta descendente, al igual que en tronco supraaórtico. No se observan linfonodos aumentados de tamaño a nivel mediastínico ni hiliar. No se observan condensaciones pulmonares. Se evidencian 5 nódulos pulmonares, el mayor de ellos localizado a nivel del segmento basal lateral del lóbulo inferior izquierdo de aproximadamente 8 mm de diámetro mayor. No se observa derrame pleural ni neumotórax.
Impresión: Nódulos pulmonares que en el contexto clínico pueden corresponder a implantes secundarios. Ateromatosis cálcica aórtica.